Tomografía computada de tórax

Hallazgos:
Árbol tráqueo-bronquial principal permeable, con opacidades filantes que se modifican con tos. Grandes vasos mediastínicos de trayecto y calibre normal. Pulmones bien insuflados, sin imágenes de condensación. Nódulo pulmonar de 6mm basal derecho adosado a la pleura en pared posterior. Nódulo de 5 mm en LSD, de aspecto indeterminado. Nódulo pulmonar de aspecto sólido de 4 mm en LSI en contacto con la cisura. Imágenes quísticas en parénquima pulmonar, la mayor de ellas 8 mm en LII, sugerentes de enfisema pulmonar. No se observa derrame pleural. No se observan linfonodos mediastínicos aumentados de tamaño en rango patológico. Corazón de tamaño normal.

Impresión diagnóstica:
Pequeños nódulos pulmonares de naturaleza indeterminada Signos de enfisema pulmonar.